TC DE TÓRAX
DESCRIPCIÓN DE HALLAZGOS: Vía aérea central permeable. Pulmones de volumen conservado, tenue opacidad periférica de aspecto residual en lóbulos inferiores. No observo nódulos pulmonares sospechosos. Adherencias pleurales en el seno costofrénico derecho, no observo derrame pleural ni pericárdico. Corazón y vasos mediastínicos de calibre y trayecto normal, no hay adenopatías ni masas mediastino. No se demostró lesión ósea destructiva. Leve ateromatosis cálcica de la torácica.
IMPRESIÓN DIAGNÓSTICA: Sin evidencias de diseminación al tórax.